HALLAZGOS: Examen técnicamente limitado, con buena opacificación de la arteria pulmonar y principales, pero no se logra adecuada opacificación de ramas segmentarias del lóbulo superior derecho debido a la presencia de artefacto de endurecimiento del haz. No se observan defectos de llene categóricos en el árbol arterial pulmonar sugerentes de con trombos en las condiciones descritas. Tronco de la arteria pulmonar de 25 mm de diámetro. Cámaras cardiacas de tamaño conservado, con relación VD/VI < 1. Grandes vasos mediastínicos sin alteraciones. Ateromatosis aórtica y coronaria. No se observan linfonodos mediastínicos aumentados de tamaño. Superficies pleurales y pericardio sin alteraciones. Árbol traqueo-bronquial principal permeable. Pulmones adecuadamente insuflados, sin imágenes de condensación ni nódulos. Atelectasias subsegmentarias bibasales. Esqueleto torácico sin lesiones.
IMPRESIÓN DIAGNÓSTICA: Examen sin evidencia de tromboembolismo pulmonar en las condiciones descritas. Ateromatosis aórtica y coronaria.